TC de tórax
Hallazgos: Estudio de diseminación de hepatocarcinoma multifocal versus metastásico de mama, cáncer de mama en 2001. Hallazgos. Vía aérea principal permeable. Algunos cambios actínicos en la periferia del lóbulo medio. No se observa focos de condensación ni nódulos pulmonares. Banda atelectásica lingular. Muy pequeño tamaño del lóbulo tiroideo derecho. Grandes vasos mediastínicos permeables y de calibre normal, con placas de ateroma parcialmente calcificadas aórticas y en troncos supraaórticos. Corazón de tamaño normal. Calcificaciones del plano valvular aórtico y en el anillo mitral. Mínima cantidad líquido pericárdico. No se observa derrame pleural. Linfonodos mediastínicos normales. Pequeña hernia hiatal por deslizamiento. Signos de mastectomía derecha. Pequeñas áreas nodulares en la mama izquierda, inespecíficas. No se observa lesiones óseas de carácter agresivo, irregularidad cortical de arcos costales anteriores derechos, posiblemente secuelas actínicas. Signos de daño hepático crónico, con múltiples lesiones focales hipervasculares. Menor captación del contraste del riñón izquierdo, sugerente de nefropatía.
Impresión: Sin evidencias de diseminación torácica. Atrofia tiroidea derecha. Ateromatosis aórtica.